TC de tórax

Hallazgos:
Vía aérea principal permeable, tráquea dilatada. Enfisema pulmonar paraseptal sustancial y centrolobulillar moderado. Focos de condensación que comprometen los segmentos posterior del lóbulo superior derecho, superior y basales posterior y lateral del lóbulo inferior derecho y prácticamente la totalidad del lóbulo inferior izquierdo. No se identifica nódulos pulmonares de carácter sospechoso ni derrame pleural. Catéter yugular derecho con extremo distal en vena braquiocefálica derecha. Dilatación de la aorta ascendente, mide 40 mm. Calcificaciones parietales aórticas. Corazón de tamaño normal. Calcificaciones coronarias. No se observa derrame pericárdico. Sonda enteral avanzada a abdomen. Sin lesiones óseas de carácter agresivo. Signos de daño hepático crónico con hipertensión portal caracterizada por esplenomegalia, extensa ascitis y colaterales porto - sistémicas. Pequeña calcificación inespecífica en el segmento hepático VI. Cálculo de 5 mm en el seno renal izquierdo. Trayecto de catéter en flanco izquierdo.

Impresión diagnóstica:
Neumonía multifocal, compatible con neumonía aspirativa. Extenso enfisema pulmonar. Dilatación de aorta ascendente. Ateromatosis aortocoronaria. Daño hepático crónico con hipertensión portal. Nefrolitiasis izquierda no obstructiva.